Tomografía computada de tórax

Hallazgos:
Reservorio quimioterapia en región pectoral derecha, con extremo distal del catéter en vena cava superior. Árbol traqueobronquial principal permeable. No se observan imágenes de condensación. Estabilidad de tamaño del nódulo sólido de 3 mm del segmento basal lateral izquierdo (Imagen 219. No se han aparecido nuevos nódulos pulmonares mayores a 3 mm. Las densidades reticulares intralobulilares bilaterales de distribución preferentemente cortical asociadas a tenue vidrio esmerilado y con escasas bronquiolectasias por tracción, se mantienen sin cambios significativos. No han aparecido focos de condensación, panalización ni bronquiectasias significativas. Grandes vasos mediastínicos de calibre y trayecto conservados. Pequeñas placas ateromatosas hipodensas y cálcicas aórticas. Pericardio fino, sin derrame. No se observa derrame pleural. Corazón de tamaño normal. Calcificaciones en vasos coronarios. No se observan adenopatías mediastínicas ni hiliares. Esqueleto torácico sin lesiones de aspecto agresivo evidentes.

Impresión:
Enfermedad pulmonar difusa con incipientes elementos de fibrosis, estable. Puede estar en contexto de toxicidad a drogas. Estabilidad del nódulo pulmonar del LII. Ateromatosis aórtica y coronaria.